Descripción de hallazgos: Árbol traqueo-bronquial principal permeable. Persisten sin cambios los nódulos sólidos pulmonares y subpleurales de hasta 5 mm en el ápice pulmonar derecho, visualizados en el estudio previo. Persiste la opacidad nodular en vidrio esmerilado de 5 mm (imagen 264) y otra opacidad en vidrio esmerilado adyacente, ambos en el segmento basal posterior del lóbulo inferior derecho, sin cambios significativos respecto a estudio previo. Bronquiectasias quísticas de diferentes tamaños agrupadas en el segmento ápicoposterior del lóbulo superior izquierdo, sin cambios. No se observan imágenes de condensación. Superficies pleurales y pericardio sin alteraciones. Corazón de tamaño normal. Grandes vasos mediastínicos de trayecto y calibre normales. No se observan linfonodos mediastínicos aumentados de tamaño. Cambios degenerativos de la columna dorsal. Foco esclerótico en aspecto lateral del octavo arco costal derecho, sin cambios.
Impresión: Pequeños nódulos pulmonares y opacidades en vidrio esmerilado derechos, inespecíficos, sin cambios. Bronquiectasias y secuela pleuropulmonar apical izquierda sin cambios.